TC de tórax
Hallazgos: Árbol tráqueo bronquial principal permeable. Pulmones bien insuflados, sin imágenes de condensación. Nódulo calcificado de 3 mm en el lóbulo superior derecho (Imagen 115), benigno. No se observa otros nódulos. Superficies pleurales y pericardio sin alteraciones. Corazón de tamaño normal. Grandes vasos mediastínicos de calibre y trayecto habituales. Ateromatosis aórtica y coronaria. No se identifica linfonodos mediastínicos aumentados de tamaño. Esqueleto torácico sin lesiones traumáticas ni destructivas. Reservorio de quimioterapia subcutáneo pectoral derecho, con catéter con extremo distal insinuado en la aurícula derecha.
Impresión: Examen sin evidencias de diseminación torácica de primario conocido. Leve ateromatosis aortocoronaria.